INFORME DE TC DE TÓRAX
HALLAZGOS: Tráquea y bronquios permeables, de calibre conservado. Engrosamiento bronquial de predominio basal bilateral. Focos de relleno alveolar de predominio periférico, asociado a gruesas bandas parenquimatosas, algunas de engrosamiento septal. Atelectasia parcial y condensación subpleural en el lóbulo medio, asociado a nódulos agrupados, algunos con morfología de arbol en brote, escasos. El foco de condensación del lóbulo superior izquierdo, visible previamente, ha evolucionado hacia un tenue aumento de atenuación en vidrio esmerilado. No se observan nódulos sospechosos. Derrame pleural derecho marginal. Grandes vasos del mediastino de trayecto y calibre conservado. Arteriosclerosis aórtica y coronaria. Corazón aumentado de tamaño, a expensas del ventrículo izquierdo. No se observan adenopatías hiliares o mediastínicas. No se identifica lesiones óseas.
IMPRESIÓN: Focos de relleno alveolar bilateral que impresionan corresponder a la evolución de una neumonia, con mayor probabilidad aspirativa, dado el contexto clínico. Derrame pleural derecho marginal. Cardiomegalia.